Tomografía computada de tórax

Descripción de hallazgos:
Árbol traqueo-bronquial principal permeable. Pequeñas opacidades en vidrios esmerilado, de distribución peribroncovascular, bilaterales y multifocales, con predominio en el lóbulo superior derecho Signos de engrosamiento del intersticio periferico y axial. No se observa derrame pleural. Pericardio sin alteraciones. Corazón de tamaño normal. Grandes vasos mediastínicos de trayecto y calibre normales. Reservorio de quimioterapia en la región pectoral derecha con un cateter venoso central cuyo extremo distal se ubica en la vena cava superior. No se observan linfonodos mediastínicos aumentados de tamaño. Esqueleto torácico sin lesiones traumáticas ni infiltrativas evidentes.

Impresión:
Opacidades en vidrio esmerilado bilaterales, de predominio en el lóbulo superior derecho de probable origen infeccioso.